Tomografía computada de tórax
Hallazgos: Examen parcialmente limitado por artefacto de movimiento. Árbol traqueo-bronquial principal permeable, con desviación traqueal a derecha. algunas secreciones traqueales. Leve enfisema paraseptal. Opacidades reticulares bilaterales de distribución periférica, asociado a bronquiectasias y bronquiolectasias por tracción y panalización con gradiente ápico basal y algunas opacidades en vidrio esmerilado. Focos de relleno alveolar con algunas opacidades en vidrio esmerilado circundantes en el segmento apical del lóbulo superior derecho, segmento lateral del lóbulo medio y del segmento apicoposterior del lóbulo superior izquierdo, asociado a engrosamiento de las paredes bronquiales. Derrame pleural bilateral, moderado a izquierda y leve a derecha. Derrame intracisural derecho. Corazón aumentado de tamaño, a expensas de las cavidades cardíacas izquierdas. Leve derrame pericárdico. Ateromatosis cálcica de las arterias coronarias. Tronco de la arteria pulmonar aumentada de calibre, mide 31 mm en su eje transverso. Ateromatosis cálcica del cayado aórtico y vasos supraaórticos. Linfonodos aumentados de tamaño, de hasta 14 mm en la región paratraqueal inferior derecha. Adenopatías axilares bilaterales. Fracturas costales derechas, que comprometen desde la 4° hasta la 9ª costilla. Colecistolitiasis. Hernia hiatal por deslizamiento.
Impresión: Enfermedad pulmonar difusa con elementos de fibrosis, con patrón consistente con UIP. Focos de relleno alveolar multifocales, con algunas opacidades en vidrio esmerilado y engrosamiento de paredes bronquiales, sugerente de cuadro inflamatorio - Infeccioso. Enfisema paraseptal. Derrame pleural bilateral, moderado a izquierda. Leve derrame pericárdico Tronco arteria pulmonar aumentado de calibre. Adenopatías mediastínicas y axilares bilaterales, de aspecto inespecífico. Corazón aumentado de tamaño, a expensas de las cavidades cardíacas izquierdas. Ateromatosis cálcica aórtica, de los vasos supraaórticos y arterias coronarias. Fracturas costales derechas. Colecistolitiasis. Hernia hiatal por deslizamiento.